Tomografía computada de tórax
Descripción de hallazgos: Árbol traqueo- bronquial principal permeable. Pulmones adecuadamente insuflados, sin imágenes de condensación ni nódulos sospechosos. Escaso enfisema paraseptal en lóbulos superiores. Tenue opacidad mal delimitada en vidrio esmerilado del lóbulo superior derecho de aspecto inflamatorio. Superficies pleurales en pericardio sin alteraciones. Corazón de tamaño normal. Grandes vasos de trayecto y calibre normales. Moderada ateromatosis cálcica de arterias coronarias. Ateromatosis cálcica en la raíz aórtica aorta descendente y vasos supraaórticos. No se observan calcificaciones de la aorta ascendente. No hay contacto directo de estructuras cardíacas o vasculares con la cara posterior del esternón, existiendo un plano de clivaje adiposo. No se observa linfonodos mediastínicos aumentados de tamaño. Esqueleto torácico sin lesiones traumáticas ni destructivas.
Impresión: Escaso enfisema pulmonar. Ateromatosis aortocoronaria y vasos supraaórticos.